INFORME DE TC DE TÓRAX

DESCRIPCIÓN DE HALLAZGOS:
Leve artefacto de movimiento respiratorio. Adecuado contraste de arteria pulmonar y ramas principales. No se observa defectos de llene sugerentes de trombos. El tronco de la arteria pulmonar mide aproximadamente 26 mm. Corazón de tamaño normal, con una relación de VD/VI menor a 1. Aorta torácica de calibre conservado. No se observa linfonodos mediastínicos aumentados de tamaño. Pequeñas opacidades de relleno alveolar en la periferia del lóbulo del segmento basal anteromedial del lóbulo inferior izquierdo. No se observa derrame pleural. Pequeña imagen focal hipodensa hepática de 4 mm.

IMPRESIÓN:
Examen sin evidencias de tromboembolismo pulmonar.